Hallazgos: Tronco de la arteria pulmonar de calibre normal. No observo defecto de llene que sugieran la presencia de trombo. No observo ramas ocluidas ni estenóticas. Las arterias bronquiales son de calibre normal. No hay opacidades pulmonares sugerentes de infarto, atelectasia de segmentos basales bilaterales. Derrame pleural bilateral de moderada cuantía. Elevación del hemidiafragma derecho. Corazón de tamaño normal. Aorta torácica de calibre y trayecto normal con leve calcificación del cayado. Vía venosa izquierda con extremo distal en tronco venoso, derecha con extremo distal en vena cava superior. Tubo traqueal bien posicionado.
Impresión diagnóstica: Sin evidencias de trombo embolismo pulmonar actual. Derrame pleural bilateral, atelectasia bi basal.